Informe de TC de tórax

Hallazgos:
Tráquea y bronquios principales permeables, de calibre normal. Tapones mucosos en vía aérea distal. El foco condensante del lóbulo superior derecho ha disminuido muy significativamente de tamaño, densidad, y se ha cavitado. Nódulo pulmonar del segmento posterior del lóbulo superior derecho de 5 mm, y opacidades nodulares con broncograma aéreo apicales izquierdas, sin cambios. Trazas de enfisema centrolobulillar y paraseptal. No se observa derrame pleural ni neumotórax. Adenopatía hiliar derecha de 8 mm en estudio previo medía 12 mm. Corazón de tamaño normal. Grandes vasos mediastínicos de trayecto y calibre normal. Nódulos hipodensos bilaterales en glándula tiroidea. Cambios degenerativos de columna lumbar. Esqueleto torácico sin lesiones infiltrativas.

Impresión:
Disminución significativa del tamaño de los focos de condensación en lóbulo superior derecho, con aparición de una cavitación central. Disminución de tamaño de adenopatía hiliar derecha. Nódulos pulmonares de naturaleza indeterminada, estables. Enfisema pulmonar leve. Nódulos tiroideos bilaterales.